Informe de TC de tórax

Descripción de hallazgos:
Arbol tráqueo bronquial permeable. Grandes vasos mediastínicos sin alteraciones. El tronco de la arteria pulmonar se observa de calibre en límite normal superior. No se observa linfonodos mediastínicos mayores de 10 mm. en el eje menor. Cámaras cardíacas de tamaño normal. Se confirma la presencia de un nódulo de 2.3 cm. de diámetro en el segmento medial del lóbulo medio y contactando con la superficie pleural. Presenta una calcificación central de 5 mm. de diámetro. Adyacente a la calcificación presenta un área hipodensa que en algunas zonas alcanza a valores de atenuación de - 20 UH, por lo que pudiera corresponder a grasa. Segmento superior del lóbulo inferior derecho de aproximadamente 2 mm. de diámetro. No se observa derrame pleural. Las estructuras vasculares mediastínicas no presentan alteraciones.

Impresión:
Nódulo pulmonar del lóbulo medio. Por la calcificación gruesa central y el área hipodensa cercano al rango de tejido adiposo cabe plantear como primera posibilidad un hamartoma.